TC de tórax

Hallazgos:
Examen técnicamente adecuado, con buena opacificación de la arteria pulmonar y sus ramas. No se observan defectos de llene en el árbol arterial pulmonar compatibles con trombos. Tronco de la arteria pulmonar de 29 mm de diámetro. Cámaras cardiacas de tamaño conservado, con relación VD/VI < 1. Ateromatosis cálcica aórtica. Adenopatías paratraqueales y subcarinales de hasta 20 mm. Superficies pleurales y pericardio sin alteraciones. Árbol traqueo-bronquial principal permeable. Enfisema pulmonar moderado, con bulas en lóbulos inferiores. Áreas de densidad en vidrio esmerilado y focos de condensación de predominio en lóbulos inferiores. Nódulos pulmonares bilaterales, el de mayor tamaño mide 22 mm. Y presenta cvitacion, ubicado en LID. Colelitiasis.

Impresión diagnóstica:
Examen sin evidencias de tromboembolismo pulmonar. Patrón de relleno alveolar multifocal, con mayor compromiso de lóbulos inferiores. Enfisema y bulas pulmonares. Nódulos pulmonares múltiples, uno de ellos cavitado. Colelitiasis.